TC DE TÓRAX
DESCRIPCIÓN DE HALLAZGOS: Tráquea y bronquios principales permeables. En el segmento posterior del lóbulo inferior derecho se observan bronquios dilatados y formaciones nodulares peribronquiales, de contornos bien definidos, que pueden corresponder a un compromiso infeccioso de la vía aérea. No se observan focos de condensación ni signos de neumopatía intersticial. Grandes vasos de calibre y configuración normal. Adenopatías mediastínicas paratraqueales superiores, inferiores y subcarinal. Adenopatías hiliares derechas. No se observan evidentes focos de necrosis ni calcificaciones. Adenopatías cervicales bajas. Colección superficial en la base del cuello de 4x 2.5 cm de diámetro.
IMPRESIÓN: Adenopatías cervicales. Adenopatías mediastínicas e hiliar derecha. Colección en la base del cuello. Dilatación bronquial peribronquiales, compatible con exudado en la vía aérea que puede corresponder a un compromiso infeccioso a este nivel. Se sugiere descartar una TBC.